Informe de TC de tórax

Descripción de hallazgos:
Examen técnicamente adecuado, con buena opacificación de la arteria pulmonar y sus ramas. No se observan defectos de llene en el árbol arterial pulmonar compatibles con trombos. Tronco de la arteria pulmonar de 25 mm de diámetro. Cámaras cardiacas de tamaño conservado, con relación VD/VI < 1. Grandes vasos mediastínicos sin alteraciones. Ateromatosis aórtica. No se observan linfonodos mediastínicos aumentados de tamaño. Leve derrame pleural bilateral. No se identifica derrame pericárdico. Árbol traqueo-bronquial principal permeable. Se identifican múltiples opacidades nodulares parenquimatosas, con halo en vidrio esmerilado que comprometen todos los lóbulos pulmonares, predominio en los lóbulos superiores y presentan distribución central, asociado a engrosamiento septal liso en forma bilateral. Esqueleto torácico sin lesiones de aspecto agresivo. Ginecomastia bilateral. Nódulo subcutáneo anterior al pectoral mayor izquierdo de 10 mm. En segmento visible del abdomen se identifica cicatriz renal izquierda.

Impresión diagnóstica:
Examen sin evidencias de tromboembolismo pulmonar. Opacidades parenquimatosas nodulares con halo en de esmerilado asociado a engrosamiento septal, que puede estar en contexto de congestión pulmonar. Considerar dentro diferencial aspergilosis Angio invasiva según el lado inmuno compromiso del paciente. Derrame pleural bilateral. Ateromatosis aórtica. Ginecomastia bilateral. Nódulo subcutáneo pectoral izquierdo, indeterminado. Cicatriz renal izquierda.